Tomografía computada de tórax

Descripción de hallazgos:
Árbol traqueo-bronquial principal permeable. Persiste neumotórax derecho, de mayor cuantía. Reexpansión pulmonar, con disminución de la atelectasia del lóbulo medio e inferior derecho y lóbulo inferior izquierdo. No se observa derrame pleural ni nódulos sospechosos. Pericardio sin alteraciones. Corazón de tamaño normal. Grandes vasos mediastínicos de trayecto y calibre normales. No se observan linfonodos mediastínicos aumentados de tamaño. Tubo de pleurostomía derecho, con extremo distal en lóbulo superior ipsolateral. Enfisema subcutáneo de las partes blandas adyacentes al hemitórax derecho y región supraclavicular ipsilateral. Esqueleto torácico sin lesiones traumáticas ni infiltrativas evidentes. Espondilosis dorsal. Sonda enteral, con extremo distal en estómago.

Impresión diagnóstica:
Neumotórax derecho, de mayor magnitud que en estudio previo. Atelectasias segmentaria de ambos lóbulos inferiores y lóbulo medio.